Hallazgos:
Examen técnicamente adecuado, con buena opacificación de la arteria pulmonar y sus ramas. No se observa defectos de llene en el árbol arterial pulmonar compatibles con trombos. Tronco de la arteria pulmonar de calibre normal. Cámaras cardiacas de tamaño conservado, con relación VD/VI < 1. Escasas placas ateromatosas calcificadas en la aorta. No se observa linfonodos mediastínicos aumentados de tamaño. Superficies pleurales y pericardio sin alteraciones. No se observa derrame pleural. Árbol traqueo-bronquial principal permeable. Leve dilatación bronquial en los lóbulos inferiores y lóbulo medio. Atelectasias basales subsegmentarias y parcial del lóbulo medio. No se observa imágenes de condensación ni nódulos. Área hipodensa hipovascularizada en el parénquima periférico de la língula, posiblemente secuelar. Esqueleto torácico sin lesiones infiltrativas. Leve acuñamiento cuerpo vertebral T9. Tiroides aumentada de tamaño. Pequeña hernia hiatal por deslizamiento.

Impresión:
Examen sin evidencias de tromboembolismo pulmonar. Atelectasias bibasales. Escasas bronquiectasias cilíndricas bilaterales. Ateromatosis aórtica. Bocio difuso. Pequeña hernia hiatal.